Tomografía computada de tórax

Hallazgos:
Examen técnicamente adecuado, con buena opacificación de la arteria pulmonar y sus ramas. Defecto de llene hipodenso asociado a dilatación de las arterias para los segmentos basal anterior y basal posterior del lóbulo inferior derecho. Tronco de la arteria pulmonar de 25 mm de diámetro. Cámaras cardiacas de tamaño conservado, con relación VD/VI < 1. Grandes vasos mediastínicos de trayecto y calibres conservados. Ateromatosis cálcica aorto-coronaria y de vasos supraaórticos. No se observan linfonodos mediastínicos aumentados de tamaño. Superficies pleurales y pericardio sin alteraciones. Árbol traqueo-bronquial principal permeable. Pulmones adecuadamente insuflados, sin imágenes de condensación ni nódulos. Discreto enfisema paraseptal apical bilateral y algunos focos de enfisema centrolobulillar. Esqueleto torácico sin lesiones traumáticas ni infiltrativas evidentes. Hígado de forma y tamaño conservado con disminución difusa de su densidad compatible con infiltración grasa.

Impresión:
Tromboembolismo pulmonar de aspecto agudo de las ramas segmentarias basal anterior y posterior del lóbulo inferior derecho. Ateromatosis aorto-coronaria y de vasos supraaórticos. Leve enfisema paraseptal apical bilateral y algunos focos de enfisema centrolobulillar. Esteatosis hepática. Nota: Se avisa a médico de turno, resultado de examen.